Informe de TC de tórax
Hallazgos: Tráquea y bronquios principales permeables. Estructuras vasculares mediastínicas de trayecto y calibre normales. Ateromatosis cálcica aórtica. No se observa linfonodos mediastínicos aumentado de tamaño. Enfisema centrolobulillar. No se observa nódulos pulmonares sospechosos. Opacidades en vidrio esmerilado y densidades reticulares intralobulillares en ambas bases pulmonares, de distribución central y periférica, configurando un patrón en mosaico que se acentúa en espiración. Se asocia a algunas formaciones quísticas con contenido aéreo y escasas bronquiectasias por tracción. No se observa panal. Escasas densidades irregulares corticales en ambos lóbulos superiores. Corazón de tamaño conservado. Calcificaciones en arterias coronarias. No se observa derrame pericárdico. Pequeñas imágenes nodulares hipodensas tiroideas bilaterales. Secuelas de fracturas costales derechas.
Impresión diagnóstica: Sin evidencia de diseminación intratorácica de su enfermedad la base. Enfisema pulmonar leve. Signos de enfermedad intersticial de predominio en las bases, inconsistente con UIP, con elementos que hacen plantear la posibilidad de neumonitis por hipersensibilidad. Ateromatosis aortocoronaria.